TC DE TÓRAX

DESCRIPCIÓN DE HALLAZGOS:
Árbol tráqueo-bronquial principal permeable. Pulmones sin imágenes de condensación. Nódulo calcificado de 3 mm en el lóbulo medio, benigno. No se observa derrame pleural. Grandes vasos mediastínicos de trayecto y calibre normales. Arteria vertebral izquierda con origen en el arco aórtico como variante anatómica. No se observa linfonodos mediastínicos aumentados de tamaño. Corazón de tamaño normal.

IMPRESIÓN:
Examen sin hallazgos de significado patológico.